Tomografía computada de tórax

Hallazgos:
Árbol traqueo bronquial principal permeable. Nódulo en lóbulo superior derecho (imagen 62), y en LID (Im 98), sin cambios respecto a examen previo. Bronquiectasias aisladas del lóbulo inferior derecho, sin cambios respecto a examen previo. Pequeñas atelectasias subsegmentarias de lóbulo medio y língula. Superficies pleurales y pericardio sin alteraciones. Corazón de tamaño normal. Cateter venoso subclavio izquierdo con extremo distal en orejuela derecha Grandes vasos mediastínicos de trayecto normal. Aorta ascendente de 41 mm, con calcificaciones parietales y en válvula aortica. Tronco de la arteria pulmonar de calibre normal No se observan linfonodos mediastínicos aumentados de tamaño. Esqueleto torácico sin lesiones traumáticas o destructivas evidentes.

Impresión:
Pequeños nódulos pulmonares, sin cambios respecto a examen previo. Ateromatosis cálcica de la aorta. Valvulopatía aórtica.